Informe de TC de tórax
Hallazgos: Árbol traqueo-bronquial principal permeable. Persisten opacidades en banda y en vidrio esmerilado bibasales, de distribución peribroncovascular, predominio a izquierda, asociado a disminución de volumen de los lóbulos inferiores. No se observan nódulos pulmonares de aspecto sospechoso. Sin evidencia de derrame pleural. Grandes vasos mediastínicos de calibre habitual. Ateromatosis cálcica de vasos supraaórticos, aorta y arterias coronarias. Corazón aumentado de tamaño a expensas de cavidades izquierdas. No se observa derrame pericárdico. No se observan adenopatías mediastínicas. Sin lesiones óseas de aspecto agresivo.
Impresión: Opacidades de aspecto residual en lóbulos inferiores.